Informe de TC de tórax

Hallazgos:
Adecuado contraste de la arteria pulmonar y sus ramas, defectos de llenado lineales excéntricos en la rama para los segmentos anterior del lóbulo superior derecho, basal posterior del lóbulo inferior derecho y en rama basal anteromedial del lóbulo inferior izquierdo. Dilatación de la arteria pulmonar, mide 43 mm. Corazón de tamaño normal. Leve derrame pericárdico. Aorta permeable de calibre normal. Dilatación leve de arterias bronquiales hasta 3 mm. Leve derrame pleural derecho. Vía aérea principal permeable. Extensos focos de condensación y vidrio esmerilado bilaterales, tanto peribroncovasculares como periféricos, de predominio en lóbulos superiores,, que no estaban presentes en examen previo. Leve enfisema pulmonar paraseptal. Discreto engrosamiento septal liso pulmonar apical sin lesiones óseas de carácter agresivo.

Impresión:
Hallazgos compatibles con tromboembolismo pulmonar crónico segmentario bilateral e hipertensión pulmonar. Leve derrame pleural derecho. Extensa neumonía multifocal. Enfisema pulmonar.